TC de tórax

Hallazgos:
Traqueostomía, con extremo distal a 42 mm de la carina. Árbol traqueo-bronquial principal permeable. Condensaciones que comprometen en la totalidad del lóbulo inferior derecho, gran parte del lóbulo inferior izquierdo, el segmento posterior del lóbulo superior derecho y también parte del lóbulo medio, de mayor tamaño que en estudio previo. Han aparecido focos de relleno alveolar y vidrio esmerilado en el lóbulo superior derecho y língula. De línea Han disminuido los signos de edema intersticial pulmonar. Derrame pleural bilateral leve, mayor a izquierda, de mayor cuantía que en estudio anterior. Neumotórax bilateral leve, el derecho de leve mayor cuantía y a izquierda sin cambios. Corazón de tamaño normal, derrame pericárdico leve, de menor cuantía. Grandes vasos mediastínicos de calibre y trayecto normales. Elementos de fijación de columna dorsal, que generan artefacto que limita la evaluación del examen. Esqueleto torácico sin lesiones óseas infiltrativas. Tubos de pleurostomía bilaterales, sin cambios de posición. Sonda enteral con extremo distal en cuerpo gástrico. Se ha retirado el catéter yugular derecho. Catéter central izquierdo con extremo distal en vena innominada. Signos de edema del tejido adiposo subcutáneo de la pared toracoabdominal.

Impresión:
Condensaciones bilaterales compatibles con neumonia multifocal, de mayor extensión que en examen previo. Derrame pleural bilateral, mayor a izquierda. Neumotórax bilateral leve. Derrame pericárdico leve. Disminución de los signos de edema intersticial. Resto sin cambios significativos.